Hallazgos:
Opacidades pleuropulmonares periféricas, de predominio de lóbulos superiores con bronquiolectasias por tracción y disminución de volumen en segmentos apicales. Sin cambios significativos respecto a examen del 11.03.2015. Suturas metálicas en zona de biopsia quirúrgica en LSD. Derrame pleural laminar a derecha. Leve dilatación de estructuras bronquiales centrales. No se observan linfonodos mediastínicos mayores a 10 mm. Tráquea y bronquios principales permeables. Corazón de tamaño normal.

Impresión:
Patrón pulmonar fibrosante de lóbulos superiores, con engrosamientos pleuropulmonares periféricos sugerentes de fibroelastosis pleuropulmonar, sin cambios significativos respecto a examen previo. Derrame pleural laminar a derecha.